Informe de TC de tórax
Descripción de hallazgos: Árbol tráqueo-bronquial principal permeable. Engrosamiento de las paredes bronquiales, de predominio hacia ambos lóbulos inferiores. Leve cambios cicatriciales en el segmento ápico posterior izquierdo asociado a dilatación bronquial focal a este nivel. Tenues imágenes de enfisema centrolobulillar. Atelectasia parcial de en lóbulo medio. Bronquiectasias de predominio cilíndricas bilaterales, más numerosas en segmentos basales de ambos lóbulos inferiores. Tenues áreas de disminución de la atenuación del parénquima, especialmente a derecha. No se observan imágenes de condensación ni nódulos sospechosos. Corazón de tamaño normal. Grandes vasos mediastínicos de trayecto y calibre conservados. Extensas placas de calcio en la pared aórtica y arterias coronarias. No se identifican lesiones óseas traumáticas ni destructivas en el esqueleto óseo torácico. Nódulo hipodenso en el lóbulo tiroideo derecho de 14 mm.
Impresión diagnóstica: Enfisema pulmonar. Bronquiectasias bilaterales. Signos de obstrucción de la vía aérea distal (bronquiolitis constrictiva). Ateromatosis aórtica y coronaria.